Informe de TC de tórax

Hallazgos:
Examen técnicamente adecuado, con buena opacificación de la arteria pulmonar y sus ramas. No se observan defectos de llene en el árbol arterial pulmonar compatibles con trombos. Tronco de la arteria pulmonar de 27 mm de diámetro. Cámaras cardiacas de tamaño conservado, con relación VD/VI < 1. Grandes vasos mediastínicos sin alteraciones. Ateromatosis calcificada aórtica, troncos supraaórticos y arterias coronarias. Adenopatías subcarinales de 11 mm No se observa derrame pleural ni pericárdico. Árbol traqueo-bronquial principal permeable. Engrosamiento de paredes bronquiales en ambos pulmones, de predominio en bases pulmonares, con imágenes nodulillares centrolobulillares y arbol en brote en la base pulmonar derecha. Esqueleto torácico sin lesiones infiltrativas.

Impresión diagnóstica:
Examen sin evidencias de tromboembolismo pulmonar. Engrosamiento de paredes bronquiales en ambos pulmones, de predominio en bases pulmonares, con imágenes nodulillares centrolobulillares y arbol en brote en la base pulmonar derecha. Considerar proceso inflamatorio infeccioso en evolucion. Ateromatosis calcificada aórtica, troncos supraaórticos y arterias coronarias. Adenopatías subcarinales de 11 mm, de aspecto inespecífico.